TOMOGRAFÍA COMPUTADA DE TÓRAX

HALLAZGOS:
Traquea y bronquios permeables, de calibre conservado. Parénquima pulmonar de estructura normal, sin focos de condensación. Nódulo de 9 mm en el segmento lateral del lóbulo medio, de morfología irregular. Nódulo de 4 mm en el segmento basal lateral del lóbulo inferior izquierdo. Superficies pleurales normales, sin derrame. Grandes vasos de trayecto normal. Aumento de calibre del tronco de la arteria pulmonar, mide 31 mm. Corazón aumentado de tamaño a expensas principalmente de las cavidades izquierdas. Pericardio sin alteraciones. Linfonodos hiliares y mediastínicos de tamaño normal. No se observan adenopatías cervicales inferiores o axilares. Nódulo mamario izquierdo de 3.8 cm de diámetro que debe corresponder a la lesión primaria. Nódulo tiroideo derecho de 3,3 x 2,4 cm como hallazgo incidental.

IMPRESIÓN DIAGNÓSTICA:
Neoplasia de mama izquierda. Nódulos pulmonares de naturaleza indeterminada. Corazón aumentado de tamaño. Aumento de calibre del tronco de la arteria pulmonar. Nódulo tiroideo como hallazgo incidental.